Hallazgos:
Árbol traqueo-bronquial principal permeable. Pulmones adecuadamente insuflados, sin imágenes de condensación. No han aparecido nuevos nódulos, los descritos previamente en el LSI y LII menores a 2 mm, no han variado. Superficies pleurales y pericardio sin alteraciones. Corazón de tamaño normal. Grandes vasos mediastínicos de trayecto y calibre normales. No se observan linfonodos mediastínicos aumentados de tamaño. Esqueleto torácico sin lesiones traumáticas ni infiltrativas evidentes. Signos de esófago - entero anastomosis.

Impresión:
Pequeños nódulos pulmonares izquierdos, inespecíficos, sin cambios respecto a estudio previo.